HALLAZGOS: Árbol tráqueo-bronquial principal permeable Grandes vasos mediastínicos de trayecto y calibre normal. No se observan adenopatías mediastínicas Corazón de tamaño normal. No se visualizan imágenes de condensación ni nódulos sospechosos. No se observa derrame pleural. En esqueleto toráxico no se observan imágenes óseas traumáticas o destructivas
IMPRESIÓN: Examen sin hallazgos sugerentes de diseminación tumoral intratoráxica de enfermedad basal.